Informe de TC de tórax
Descripción de hallazgos: Tráquea y bronquios principales permeables. Pulmones adecuadamente insuflados, en la periferia del lóbulo inferior izquierdo, segmento basal posterior, presenta una opacidad de base pleural, relativamente retráctil, que mide aproximadamente 15 mm, sin calcificaciones. Superficies pleurales normales. No se demostró adenopatías en mediastino. Corazón de tamaño normal. No hay adenopatías axilares ni supraclaviculares. Pequeñas opacidades centrolobulillares compatibles con bronquiolitis adyacente. Las imágenes de abdomen superior muestran una lesión del lóbulo derecho del hígado, con realce nodular discontinua periférico en fase arterial, sugerente de un hemangioma de 6 cm.
Impresión: Pequeña opacidad periférica del lóbulo inferior izquierdo, posiblemente de etiología inflamatoria infecciosa, se sugiere controlar. Lesión focal hepática sugerente de hemangioma.